Tomografía computada de tórax
Hallazgos: Árbol traqueo-bronquial principal permeable. Engrosamiento bronquial difuso. Pulmones sin imágenes de condensación. Nódulos calcificados bilaterales, benignos. No se observa nódulos sospechosos. Leve enfisema paraseptal en lóbulos superiores. Superficies pleurales y pericardio sin alteraciones. Corazón de tamaño normal. Grandes vasos mediastínicos de trayecto y calibre normales. No se observa linfonodos mediastínicos mayores de 10mm. Espondilosis dorsal junto a nódulos de Schmorl. Nódulo estirpe lipomatosa en el músculo supraescapular derecho, posiblemente lipoma, de 28 mm en el eje mayor.
Impresión diagnóstica: Leve enfisema pulmonar.